TC DE TÓRAX
HALLAZGOS: Se obtuvo buena representación del tronco y las ramas de la arteria pulmonar. Defectos de llene laminares en el extremo distal de la arteria interlobar izquierda, extendiéndose hacia ramas segmentarias del lóbulo inferior. Calibre del tronco de la arteria pulmonar alcanza 2,1 cm. La relación entre el diámetro del ventrículo derecho y el ventrículo izquierdo es menor a 1. A nivel del parénquima pulmonar no observo focos de condensación. Pequeños focos de enfisema paraseptal en el lóbulo superior izquierdo. No se observa derrame pericárdico ni derrame pleural. El calibre de las arterias bronquiales se encuentra dentro de lo normal. Aorta de calibre normal, con abundantes placas ateromatosas.
IMPRESIÓN: Hallazgos compatibles con tromboembolismo pulmonar en rama segmentaria posterior del LII